TC DE TÓRAX

HALLAZGOS:
Vía aérea central permeable. Engrosamiento bronquial difuso. Engrosamientos pleuroparenquimatosos posterolaterales biapicales, inespecíficos. No se identifican focos de condensación ni nódulos sospechosos. Vidrio esmerilado y tenue retículo periférico en lóbulo medio y língula, asociado a leve engrosamiento septal a derecha y a mínima dilatación bronquiolar a izquierda. No se aprecia panal ni bronquiectasias por tracción. Otros focos de vidrio esmerilado más tenues también periféricos parcheados en los lóbulos inferiores y en el segmento apical del lóbulo superior derecho. Algunas áreas de atrapamiento aéreo parcheadas bilaterales, de predominio en lóbulos inferiores. Enfisema paraseptal y centrolobulillar leve. No se identifica derrame pleural ni neumotórax. Corazón de tamaño normal, sin derrame pericárdico. Ateromatosis coronaria. Grandes vasos mediastínicos de trayecto y calibre normales. Ateromatosis aórtica y de vasos supraaórticos. No se observan adenopatías mediastínicas. Hernia hiatal. Calcificaciones esplénicas.

IMPRESIÓN:
Signos de enfermedad pulmonar difusa, con vidrio esmerilado y atrapamiento aéreo, patrón inconsistente con neumonía intersticial usual. Enfisema pulmonar. Ateromatosis aortocoronaria y de vasos supraaórticos. Hernia hiatal.